Tomografía computada de tórax

Descripción de hallazgos:
Tráquea y bronquio principales permeables. Bandas atelectásicas en ambos lóbulos inferiores, mayor a izquierda. Derrame pleural bilateral de carácter leve. No observo masas ni nódulos pulmonares sospechosos. Aorta y arteria pulmonar de calibre normal. Adenopatías mediastínicas en la región aorto pulmonar. No observo derrame pericárdico. El esófago torácico presenta medio de contraste en su interior, no se observa extravasación ni engrosamientos parietales evidentes. No hay signos de neumotórax ni neumomediastino. Elevación de ambos hemi diafragma por ascitis abdominal.

Impresión:
Atelectasias bi basales. Mínimo derrame pleural bilateral. Adenopatías mediastínicas posiblemente reactivas.